HALLAZGOS:
Hidroneumotórax en estudio, trasplante hepático reciente (9 de mayo de 2019). Última tomografía para comparar de mayo de 2019. Hallazgos. Vía aérea principal permeable, con algunas secreciones en el lumen a nivel de la carina. No se observa focos de condensación. Atelectasias redondas en el lóbulo medio y lóbulo inferior derecho, conocidas. Moderado hidroneumotórax derecho, finos tabiques a nivel basal, no se observa engrosamiento de la pleura parietal. No se identifica derrame pleural izquierdo. Grandes vasos mediastínicos permeables y de calibre conservado. Corazón de tamaño normal. No se observa derrame pericárdico. Várices periesofágicas. No se identificaron adenopatías. Ginecomastia bilateral. Leve acuñamiento de L1, con una erosión de márgenes escleróticos de la plataforma superior. No se observa lesiones óseas de carácter agresivo. Nódulos renales hipodensos de aspecto quístico.

IMPRESIÓN:
Moderado hidroneumotórax derecho. Atelectasias redondas en lóbulo medio y lóbulo inferior derecho.